Tomografía computada de tórax

Hallazgos:
Árbol tráqueo-bronquial principal permeable. Grandes vasos mediastínicos de trayecto y calibre normal. Escasas placas calcificadas en las paredes aorticas. Numerosos nodulos pulmonares de distintos tamaño, distribuidos al azar. Los de mayor tamaño alcanzan 10 mm de diámetro aproximadamente. No se observa derrame pleural. No se observa linfonodos mediastínicos aumentados de tamaño. Corazón de tamaño normal. Calcificaciones en arterias coronarias.

Impresión diagnóstica:
Nodulos pulmonares bilaterales, compatibles con metástasis.